INFORME DE TC DE TÓRAX
HALLAZGOS: Tráquea y bronquios permeables, de calibre conservado. No se observan masas pulmonares. Pequeño nódulo de 3 mm en el segmento anterior del lóbulo superior derecho. Areas pleurales normales. La aorta ascendente mide 40 mm y la aorta descendente 32 mm. El tronco de la arteria pulmonar mide 24 mm. Corazón de tamaño normal. Pericardio sin alteraciones. Linfonodos mediastínicos normales.
IMPRESIÓN: Pequeño nódulo derecho de naturaleza indeterminada. Leve dilatación de aorta ascendente.